TC de tórax

Hallazgos:
Árbol traqueo-bronquial principal permeable. Imagen adyacente al aspecto posterolateral derecho de la tráquea, sugerente de pequeño traqueocele. Pulmones sin imágenes de condensación ni nódulos sospechosos. Superficies pleurales y pericardio sin alteraciones. Corazón de tamaño normal. Grandes vasos mediastínicos de trayecto y calibre normales. No se observan linfonodos mediastínicos aumentados de tamaño. El esqueleto torácico no muestra lesiones infiltrativas evidentes. . Concavidad en relación al borde posterior del cuerpo vertebral de T11, con el aspecto de vertebra en mariposa. Nódulo tiroideo hipodenso derecho de 13 mm

Impresión:
Nódulo tiroideo derecho.